Tomografía computada de tórax

Hallazgos:
El enfisema pulmonar sin cambios significativos. Nódulos pulmonares estables al comparar con estudio previo. No se observan focos de condensación. Superficies pleurales normales, sin derrame. Grandes vasos de trayecto y calibre conservado. Corazón de tamaño normal. Pericardio sin alteraciones. Linfonodos hiliares y mediastínicos de tamaño normal.

Impresión diagnóstica:
Enfisema pulmonar. Nódulos pulmonares estables.